Descripción de hallazgos: Vía aérea principal permeable. No se observa focos de condensación. No se observa derrame pleural. Aorta torácica y tronco de la arteria pulmonar de calibre conservado. Corazón de tamaño normal. Leve cantidad de líquido pericárdico. Finas calcificaciones del plano valvular aórtico. Linfonodos mediastínicos de tamaño normal.
Impresión: Examen sin evidencias de diseminación intratorácica de enfermedad de base.